Tomografía computada de tórax

Descripción de hallazgos:
Pulmones hipoinsuflados y artefacto por movimiento respiratorio, que disminuye la calidad de imagen. Vía aérea principal permeable. No se observa focos de condensación ni nódulos de carácter sospechoso. Derrame pleural laminar bilateral. Dilatación de la aorta ascendente, mide 44 mm. Calcificaciones parietales aórticas y en el origen de los troncos supraaórticos. Corazón de tamaño conservado. Calcificaciones coronarias. No se observa derrame pericárdico. No se identifica adenopatías ni colecciones mediastínicas. Ascenso del hemidiafragma derecho. Esqueleto torácico sin lesiones infiltrativas o traumáticas.

Impresión:
Derrame pleural laminar bilateral. Dilatación de aorta ascendente. Ateromatosis aortocoronaria.